Informe de TC de tórax
Descripción de hallazgos: Vía aérea principal permeable. Moderado derrame pleural izquierdo y leve a derecha, con densidad de agua y sin signos de loculación. Atelectasia parcial del lóbulo inferior izquierdo. Bandas atelectásicas basales derechas. Leve engrosamiento septal liso, mayor en los lóbulos superiores. Algunas opacidades lineales y en vidrio esmerilado en el lóbulo superior izquierdo, principalmente en el segmento anterior. No se observa neumotórax. Grandes vasos mediastínicos permeables y de calibre conservado. Corazón de tamaño normal, no se observa derrame pericárdico. Glándula tiroides aumentada de tamaño, con nódulos hipodensos bilaterales. Linfonodos paracardíacos derechos de hasta 9 mm. Catéter yugular derecho con extremo distal en vena cava superior. Cambios degenerativos vertebrales multisegmentarios. Irregularidad de la superficie interna de la cortical de ambos húmeros.
Impresión: Moderado derrame pleural izquierdo, sin signos de complicación y leve derrame pleural derecho. Leves signos de edema pulmonar. Vidrio esmerilado en el lóbulo superior izquierdo, que puede ser de origen inflamatorio o congestivo. Adenopatías paracardíacas derechas. Bocio nodular. Irregularidad cortical de los húmeros, inespecífica, que se sugiere estudiar dirigidamente.